TC de tórax
Hallazgos: Condensación en el lóbulo inferior izquierdo asociado a leve derrame pleural. Discreto derrame pleural derecho. Corazón de tamaño normal. Clips quirúrgicos de revascularización miocárdica. By pass en la coronaria derecha. No se observa derrame pericárdico. En la región anterior del mediastino se visualiza una colección líquida alargada que se extiende desde la altura del ventrículo derecho hasta la base del corazón, que no capta contraste en su periferia, que impresiona corresponder a una colección residual. No observo aumento de densidad significativo del tejido adiposo mediastínico. Estructura ósea normal. No observo procesos destructivos. Lesión de continuidad en la región anterior preesternal, a la altura del manubrio. Suturas metálicas esternales continuas.
Impresión: Condensación en el lóbulo inferior izquierdo. Leve derrame pleural bilateral. Colección de aspecto residual retroesternal. Solución de continuidad en la piel presternal.